Hallazgos:
Vía aérea principal permeable. No se observa focos de condensación ni aparición de nódulos pulmonares sugerentes de diseminación. Superficies pleurales y pericardio sin alteraciones. Corazón de tamaño normal. Grandes vasos mediastínicos de trayecto y calibre normales. No se identifica linfonodos mediastínicos aumentados de tamaño. Esqueleto torácico sin lesiones infiltrativas.

Impresión diagnóstica:
Examen sin evidencia de diseminación torácica de primario conocido.